Informe de TC de tórax

Hallazgos:
Adecuada opacificación de la arteria pulmonar y sus ramas. Se identifica defectos de llenado sugerentes de trombo en la bifurcación para los segmentos basales lateral y posterior del lóbulo inferior derecho y rama del segmento anterior del lóbulo superior derecho. El calibre de la arteria pulmonar es normal, midiendo 21 mm de diámetro. Relación ventrículo derecho-izquierdo es menor a uno. Corazón de tamaño normal. No se identifica derrame pericárdico ni pleural. Aorta y sus ramas de calibre normal, permeables, con algunas placas de ateroma calcificadas en el arco. No se observa linfonodos mediastínicos mayores de 10 mm. Persiste sin cambios el nódulo en vidrio esmerilado del lóbulo superior derecho. No se identifican otras alteraciones en el parénquima pulmonar.

Impresión diagnóstica:
Hallazgos compatibles con TEP segmentario, sin signos de sobrecarga del VD. Nódulo en vidrio esmerilado sin cambios significativos respecto a examen previo en el lóbulo superior derecho.